Tomografía computada de tórax

Descripción de hallazgos:
Se logra adecuado contraste a nivel de arteria pulmonar y ramas segmentarias. No se observan defectos de llene sugerentes de trombos. Arteria pulmonar a nivel de la bifurcación de calibre normal. Malformación arteriovenosa del LM con rama aferente de 5 mm de diámetro dependiente de la arteria segmentaria medial . El vaso eferente mide 7 mm de diámetro y es rama tributaria de la vena pulmonar superior derecha. El ovillo vascular mide aproximadamente 3 x 2,6 x 2,1 cm. Grandes vasos mediastínicos de trayecto y calibre normales. Placas de ateroma de la aorta, con algunas calcificaciones. Cámaras cardiacas de tamaño normal, sin desviación de septo y con relación VD/VI menor a 1. No se identifica derrame pericárdico. Árbol tráqueo-bronquial principal permeable. Opacidades lineales apicales bilaterales, que a izquierda se asocian a algunas bronquiectasias por tracción, de aspecto cicatricial. Atelectasia subsegmentaria del lóbulo inferior derecho. Enfisema centrolobulillar de predominio en lóbulos superiores. Nódulo sólido con gruesa calcificación central y dos nódulos sólidos satélites de 4 y 5 mm de bordes definidos del segmento apical del LSD. No se observa derrame pleural. No se observa linfonodos mediastínicos aumentados de tamaño.

Impresión:
Malformación arteriovenosa del lóbulo medio. Nódulo calcificado de aspecto benigno y dos nódulos satelites de naturaleza indeterminada. Enfisema pulmonar Cambios de aspecto cicatricial en ambos ápices pulmonares. Ateromatosis aórtica.